Informe de TC de tórax

Hallazgos:
Árbol traqueo bronquial principal permeable. Extenso compromiso pulmonar difuso caracterizado por la presencia panalización y áreas de retículo con gradiente ápico-basal, predominantemente subpleural y que compromete los recesos costofrénicos. Se asocian bronquiectasias por tracción y algunas áreas de vidrio esmerilado. Con respecto a examen previo disponible de octubre de 2015, se observa aumento de los elementos de fibrosis, particularmente en lóbulos superiores mayor derecha, y en menor cuantía en lóbulo medio y língula. En segmentos anterior y posterior del lóbulo superior derecho, se observa además leve mayor compromiso de opacidad en vidrio esmerilado. Mínimo enfisema paraseptal. No se observan nódulos sospechosos. No se observa derrame pleural ni neumotórax. Grandes vasos de calibre y trayecto conservados. Tronco arterial pulmonar mide 28 mm. Corazón de tamaño conservado. Placas de ateroma calcificado en pared de aorta ascendente, arco aórtico, aorta descendente, arterias coronarias y válvula aórtica. Persisten los linfonodos paratraqueales superiores derechos e inferiores bilaterales y subaórticos, los de mayor tamaño de hasta 14 mm, sin cambios significativos. No se observan lesiones óseas traumáticas ni destructivas en esqueleto torácico. Cambios degenerativos en la columna dorsal. En cortes visibles del abdomen se observa incidentalmente una lesión hipodensa en el riñón izquierdo, la cual mide 39 mm y 3 UH de atenuación, que puede corresponder a un quiste. Nódulo suprarrenal derecho de 15 mm y 4 UH, compatible con un adenoma.

Impresión diagnóstica:
Enfermedad intersticial difusa fibrótica consistente con UIP, con signos de progresión al comparar con examen previo disponible. Las áreas de opacidad en vidrio esmerilado descritas en el lóbulo superior derecho pueden estar en el contexto de su enfermedad de base o bien ser de origen inflamatorio- infeccioso. Adenopatías mediastínicas, inespecíficas, sin cambios significativos Ateromatosis aórtica y coronaria. Lesión hipodensa renal izquierda que puede corresponder a un quiste. Adenoma suprarrenal derecho.